TC DE TÓRAX
HALLAZGOS: Tráquea y bronquios principales permeables. Estructuras vasculares mediastínicas de trayecto y calibre normales. No se observa linfonodos mediastínicos aumentados de tamaño. Corazón de tamaño normal. Pericardio fino. No se observa derrame pleural. Pequeño nódulo sólido en el segmento apicoposterior de LSI de aproximadamente 4 mm, sin cambios.
IMPRESIÓN: Pequeño nódulo pulmonar sólido estable en tamaño.